Hallazgos: Árbol tráqueo-bronquial principal permeable. Grandes vasos mediastínicos de trayecto y calibre normal. Placas de ateroma calcificados en el arco aórtico. Pulmones bien insuflados. Áreas de vidrio esmerilado bilaterales de predominio tercio medio y superior. Banda atelectásica subsegmentaria en el segmento superior del lóbulo inferior izquierdo. No se observan áreas de condensación. No se observa derrame pleural ni neumotórax. No se observa linfonodos mediastínicos aumentados de tamaño. Corazón de tamaño normal. Catéter venoso central que ingresa por vena subclavia izquierda, con extremo distal en vena cava superior. Múltiples lesiones líticas en cuerpos vertebrales, costillas y esternón.
Impresión: Áreas en vidrio esmerilado bilateral, que podrían estar en contexto de infección por gérmenes oportunistas o reacción a drogas. Lesiones líticas óseas en el contexto de su patología de base. Ateromatosis cálcica de la aorta.